Tomografía computada de tórax
Hallazgos: Dos pequeños nódulos en el lóbulo superior derecho, uno ubicado en el segmento anterior y otro en el segmento posterior de 3 mm de diámetro. Nódulo con densidad en “vidrio esmerilado” de 6 mm en el segmento superior del lóbulo inferior izquierdo. Superficies pleurales normales. Ateromatosis aórtica. Corazón de tamaño normal. No se observan linfonodos hiliares o mediastínicos aumentados de tamaño.
Impresión: Pequeños nódulos pulmonares de aspecto tomográfico indeterminado. Se sugiere control. Ateromatosis aórtica.